TC de tórax

Hallazgos:
Árbol traqueo-bronquial principal permeable. No se observa focos de condensación. No se observa nódulos sospechosos. Pequeñas áreas de enfisema centrolobulillar y paraseptal en ambos campos pulmonares. Engrosamiento pleural de 5 mm en tercio superoposterior de hemitórax derecho, irregular y sin calcificaciones. No se observa derrame pleural ni pericárdico. Corazón de tamaño normal. Grandes vasos supraaórticos de configuración normal. Imagen hipodensa que ocupa parcialmente el lumen de vena yugular interna derecha, pudiera corresponder a artefacto por flujo o a pequeño trombo. No se observa linfonodos mediastínicos aumentados de tamaño. Esqueleto torácico sin lesiones óseas traumáticas ni destructivas.

Impresión diagnóstica:
Enfisema pulmonar leve. Pequeño engrosamiento pleural apical derecho, inespecífico.